Hallazgos:
Estudio limitado por artefacto de movimiento respiratorio. Tubo traqueal ingresando por traqueostomía, bien posicionado. Vía aérea central permeable, bronquios fuentes con secreciones, la que determinan obstrucción del bronquio lobar inferior izquierdo.. Persisten las atelectasias de los segmentos basales del lóbulo inferior derecho y de casi la totalidad del lóbulo inferior izquierdo. Similar derrame pleural izquierdo laminar. No han aparecido condensaciones ni nódulos pulmonares. Enfisema pulmonar paraseptal leve y trazas de enfisema centrolobulillar sin cambios. No se observan linfonodos mediastínicos mayores de 10 mm. Corazón de tamaño normal. Sin derrame pericárdico. Calcificaciones en los velos de la válvula aórtica. Grandes vasos mediastínicos permeables y de calibre normal. Placas de ateroma calcificadas en aorta, vasos supraórticos y coronarios. Catéter venoso central periférico izquierdo con extremo distal en vena cava superior. Persiste la alteración de la estructura ósea en las cabezas humerales.

Impresión:
Atelectasia de lóbulos inferiores, con obstrucción del bronquio lobar por secreciones a izquierda. Resto sin variaciones significativas.